DESCRIPCIÓN DE HALLAZGOS: Árbol traqueo-bronquial principal permeable. No se identifica imágenes de condensación. Nódulo de 3 mm en el segmento anterior del lóbulo superior derecho (imagen 107), sin cambios. No han aparecido nuevos nódulos Superficies pleurales y pericardio sin alteraciones. Corazón de tamaño normal. Ateromatosis cálcica en arteria coronaria. Grandes vasos mediastínicos de trayecto y calibre normales. Ha disminuido de tamaño la adenopatía periesofágica, media 20 mmy actualmente mide 13 mm Disminución de tamaño de las adenopatías cervicales bajas bilaterales, midiendo 10 y 9 mm. No se identifica otros linfonodos aumentados de tamaño. Esqueleto torácico sin lesiones traumáticas ni infiltrativas evidentes. Resto sin cambios.
IMPRESIÓN: Nódulo pulmonar en el LSD, sin cambios. Disminución de tamaño de las adenopatías cervicales bajas bilaterales y periesofágica.